TC de tórax

Hallazgos:
Tráquea y bronquios principales permeables. No se observan focos de condensación ni nódulos pulmonares. No se identifica derrame pleural ni pericárdico. Corazón de tamaño normal. Grandes vasos mediastínicos permeables y de calibre normal. No se observan linfonodos mediastínicos, hiliares ni axilares aumentados de tamaño. No se observan lesiones óseas traumáticas ni destructivas.

Impresión:
Examen sin hallazgos de significado patológico.